Informe de TC de tórax

Hallazgos:
Árbol tráqueo-bronquial principal permeable. Leve engrosamiento bronquial bilateral. Tenue enfisema pulmonar centrolobulillar No se observan focos de condensación. Atelectasia subsegmentaria lateral del lóbulo medio, sin evidencia de lesión endobronquial y bandas atelectásicas en la língula. Nódulo sólido de 4 mm en segmento singular inferior. No se observa derrame pleural. Corazón de tamaño normal. Pericardio sin alteraciones. Grandes vasos mediastínicos de trayecto y calibre normal. Ateromatosis aórtica y coronaria. No se observa linfonodos mediastínicos aumentados de tamaño. No se observan lesiones óseas destructivas.

Impresión:
Enfisema pulmonar. Pequeño nódulo pulmonar de naturaleza indeterminada. Aterosclerosis aórtica y coronaria.